TC de tórax

Hallazgos:
Examen limitado por artefacto de movimiento respiratorio. Tráquea y bronquios principales permeables, secreciones ocupando parcialmente el lumen de la tráquea. Pulmones poco insuflados, con opacidades de relleno alveolar peribronquiales distribuidas en la región posterior de ambos lóbulos superiores, y segmentos basales de lóbulos inferiores, a este nivel asociada a disminución de volumen de los segmentos comprometido. No se demostró lesiones pulmonares cavitadas. Aorta torácica presenta calcificación moderada en la cara inferior del arco. Calcificación leve de arterias coronarias. Corazón de tamaño normal. Arteria pulmonar de calibre conservado. No se demostró derrame pleural, ni neumotórax. Catéter de hemodiálisis yugular derecho con extremo en aurícula derecha, vía venosa central subclavia derecha con extremo en aurícula derecha. Esófago torácico levemente dilatado, con una sonda enteral en su interior que tiene su extremo distal a nivel infradiafragmático. Significativa elevación de ambos hemidiafragmas, especialmente el derecho, en el contexto de importante ascitis visible la imagen de abdomen superior.

Impresión:
Patrón compatible con neumonía multifocal. La distribución de los focos sugiere aspiración. Elevación de ambos hemidiafragmas con atelectasia pasiva de segmentos basales de ambos lóbulos inferiores. Ateromatosis aortocoronaria.